Tomografía computada de tórax

Antecedentes clínicos:
Cáncer testicular no seminoma. No se cuenta con tomografías previas de tórax.

Descripción de hallazgos:
Vía aérea principal permeable. No se observa focos de condensación ni nódulos pulmonares de carácter sospechoso. No se observa derrame pleural. Superficie pleural lisa. Grandes vasos del mediastino permeables y de calibre normal. No se observa adenopatías. Corazón de tamaño conservado, sin derrame pericárdico. Esqueleto torácico sin lesiones destructivas.

Impresión:
Sin evidencias de diseminación secundaria.